Hallazgos:
No se observan defectos de llene en el árbol arterial pulmonar categóricos de trombos. Tronco de la arteria pulmonar de 25 mm de diámetro. Cámaras cardiacas de tamaño conservado, con relación VD/VI < 1. Grandes vasos mediastínicos sin alteraciones. No se observan linfonodos mediastínicos aumentados de tamaño. . Leve cantidad de líquido pericárdico. Árbol traqueo-bronquial principal permeable. Pulmones adecuadamente insuflados, sin imágenes de condensación. Dos opacidades nodulares en segmento basal medial y basal posterior del lóbulo inferior derecho de 6 y 12 mm respectivamente (imagen 198 e imagen 211), ambas de morfología alargada ¿impactación mucosa, linfonodos intrapulmonares?. Esqueleto torácico sin traumáticas ni infiltrativas evidentes..

Impresión:
Examen sin evidencias de tromboembolismo pulmonar. Nódulos pulmonares izquierdos.